Informe de TC de tórax

Descripción de hallazgos:
Árbol traqueobronquial principal permeable. Pulmones bien insuflados. No se observan focos de condensación ni nódulos mayores de 3 mm. Grandes vasos mediastínicos de trayecto y calibre normal. Superficies pleurales y pericardio sin alteraciones. Corazón de tamaño normal. No se observan linfonodos mediastínicos aumentados de tamaño. Esqueleto torácico sin lesiones.

Impresión:
Examen sin hallazgos significativos.